DESCRIPCIÓN DE HALLAZGOS:
Opacificación de la arteria pulmonar y sus ramas principales, no identificando defectos de llene en el árbol arterial pulmonar sugerente de tromboembolismo pulmonar. Corazón de tamaño normal, con relación VD / VI menor de 1. Pericardio fino, sin derrame. No se observa derrame pleural. Árbol traqueobronquial principal permeable. Traqueocele posterolateral derecho, no complicado. Engrosamiento difuso de los bronquios. Extensas opacidades en vidrio esmerilado periféricas y peribroncovasculares en lóbulos superiores y zonas medias. En lóbulos inferiores también se aprecian extensas opacidades en vidrio esmerilado que ocupan casi la totalidad de ambos lóbulos inferiores y se asocian a disminución de volumen y leve distorsión de la arquitectura bronquial. Enfisema paraseptal sustancial, de predominio apical y en segmentos superiores de lóbulos inferiores, con bulas enfisematosas de hasta 20 mm en regiones apicales. Trazas de enfisema centroacinar. Aorta torácica de calibre normal, con calcificaciones en el arco y aorta ascendente. Algunas calcificaciones en origen de subclavias y tronco arterioso braquiocefálico. Tronco de la arteria pulmonar mide 29 mm. Linfonodos subaórtico e hiliar derecho de hasta 10 mm y subcarinales de hasta 12 mm. Esqueleto torácico sin lesiones agresivas evidentes. Hernia hiatal por deslizamiento.

IMPRESIÓN DIAGNÓSTICA:
Estudio sin evidencia de tromboembolismo pulmonar. Múltiples opacidades en vidrio esmerilado de aspecto inflamatorio infeccioso, acorde con antecedente de referencia considerar neumonía covid 19. Enfisema pulmonar de predominio paraseptal y bullas enfisematosas. Ateromatosis aórtica y supra aórtica. Pequeñas adenopatías hiliares y mediastínicas. Hernia hiatal.